Hallazgos:
Árbol traqueo bronquial principal permeable. No se observan focos de condensación. Persiste el nódulo sólido de 6mm en el segmento superior del LII (imagen 64), sin cambios respecto a estudios previos. No han aparecido nuevos nódulos. No se observa derrame pleural. Corazón de tamaño normal. Grandes vasos mediastínicos de trayecto y calibre normales. El tronco de la arteria pulmonar mide 25mm de diámetro. Linfonodos mediastínicos de tamaño normal, sin cambios. Esqueleto torácico sin lesiones de aspecto agresivo.

Impresión diagnóstica:
Examen sin cambios significativos respecto a estudios previos.